TC de tórax
Descripción de hallazgos: Árbol traqueo-bronquial principal permeable, con escasas secreciones en la tráquea. No se identifica imágenes de condensación. Pequeño nódulo de 3 mm en el segmento apicoposterior de lóbulo superior izquierdo (imagen 99). Atelectasias subsegmentarias en lóbulo inferior izquierdo. No se observa enfisema pulmonar significativo, bulas o blebs. Tubo pleural ingresando por el quinto espacio intercostal izquierdo, con el extremo distal en el aspecto medial del lóbulo superior ipsilateral. Leve neumotórax izquierdo. No se observa derrame pleural. Corazón de tamaño normal. No se identifica derrame pericárdico. Grandes vasos mediastínicos de trayecto y calibre normales. Leve ateromatosis cálcica aórtica. Dispositivo de marcapaso en la región pectoral derecha con el extremo distal de los electrodos en orejuela derecha y pared septal del tercio medio del VD. No se observan linfonodos mediastínicos ni hiliares aumentados de tamaño. Esqueleto torácico sin lesiones. Leve espondilosis dorsolumbar. Moderado enfisema de las partes blandas torácicas izquierdas
Impresión: Leve neumotórax izquierdo. Atelectasias subsegmentarias izquierdas. Leve ateromatosis cálcica aórtica. Enfisema de las partes blandas torácicas izquierdas.